TOMOGRAFÍA COMPUTADA DE TÓRAX
HALLAZGOS: Árbol tráqueo-bronquial principal permeable. Pulmones adecuadamente insuflados. Atelectasias subsegmentarias en ambos lóbulos inferiores y lóbulo medio. Leves opacidades mal definidas en el lóbulo medio, peribronquiales. Superficies pleurales y pericárdicas sin alteraciones. Corazón de tamaño normal. Aorta de calibre y trayecto normal. Arteria pulmonar aumentada de calibre, mide 31 mm. La relación arteria pulmonar - Aorta es mayor de 1. No se observan linfonodos aumentado de tamaño. Esqueleto torácico sin lesiones traumáticas ni infiltrativas evidentes.
IMPRESIÓN: Atelectasias subsegmentarias en ambos lóbulos inferiores y lóbulo medio. Escasas opacidades en vidrio esmerilado en el lóbulo medio, posiblemente inflamatorias. Aumento de calibre de la arteria pulmonar que puede ser secundario a hipertensión pulmonar.